DESCRIPCIÓN DE HALLAZGOS:
Árbol traqueo-bronquial principal permeable. No se identifica imágenes de condensación. Pequeños nódulos sólidos subpleural de 5 mm en segmento basal posterior del lóbulo inferior izquierdo (imagen 188) y periférico de 3 mm en el segmento basal anterior del lóbulo inferior derecho (imagen 197). También se identifica otro pequeño nódulo ovalado cisural izquierdo de 3 mm (imagen 132), con aspecto de linfonodo pulmonar. Superficies pleurales y pericardio sin alteraciones. Corazón de tamaño normal. Grandes vasos mediastínicos de calibre y trayecto conservado. No se identifica linfonodos mediastínicos aumentados de tamaño. Pequeña hernia hiatal por deslizamiento. Esqueleto torácico sin evidencia de lesión traumática ni destructivas. Disminución difusa de la densidad hepática. Divertículos en colon descendente, sin signos de complicación.

IMPRESIÓN:
Pequeña hernia hiatal por deslizamiento, sin signos de complicación. Pequeños nódulos pulmonares, de naturaleza indeterminada. Esteatosis hepática difusa.